DESCRIPCIÓN DE HALLAZGOS:
Árbol traqueobronquial permeable, engrosamiento difuso de la pared bronquial. No se identifica imágenes de condensación ni nódulos pulmonares sospechosos. Tenues densidades micronodulares centrolobulillares en los lóbulos superiores periféricas, posiblemente en relación con hábito tabáquico. No se observa derrame pleural ni pericárdico. Grandes vasos mediastínicos de calibre normal. Corazón de tamaño normal. No se identifica linfonodos hiliares ni mediastínicos mayores de 10 mm. No se identifica lesiones óseas traumáticas ni destructivas en el esqueleto torácico. Algunos cuerpos extraños metálicos redondeados de hasta 11 mm en las partes blandas de la región axilar izquierda.

IMPRESIÓN:
Sin hallazgos de significado patológico específico.